Informe de TC de tórax
Hallazgos: Se contrasto adecuadamente tanto la aorta como el territorio arterial pulmonar. La aorta torácica es de calibre normal. Troncos supraaorticos de calibre y trayecto normal. Engrosamiento de los velos de válvula pulmonar con calcificaciones en su comisura. La arteria pulmonar se observa aumentada de calibre, hasta 38 mm a nivel del tronco, con adecuada permeabilidad hasta el nivel subsegmentario de sus ramas. No se identifican signos de disección aortica, hematoma intramural ni ulcera penetrante. Diámetro de aorta: - Anillo: 20 mm - Senos: 26 mm - Unión sinotubular: 16 mm - Aorta ascendente: 22 mm. - Aorta descendente: 20 mm. - Anillo mitral: 24 mm. Situs solitus atrial, bronquial y visceral. Drenaje venoso sistémico y pulmonar concordante. Con dilatación de la vena cava superior, que mide hasta 36 mm. Conexiones atrio-ventriculares y ventrículo-arteriales son concordantes. No se observan trombos intracavitarios. No se identifica derrame pericárdico. Cerclaje de alambre esternal continúo. No se observan contacto de estructuras vasculares con el esternón, siendo cercana la arteria coronaria derecha. Válvulas protésicas mecanicas aortica y mitral. Se observa una calcificación miocardica del tercio basal del VI en forma de C, que contacta el aspecto caudal de la inserción de la válvula protésica mitral, y se insinúa hacia músculos papilares. El aspecto medial, lateral y cefalico de la insecion valvular mitral no estan comprometidos. Receso del septo interventricular muscular basal, posiblemente remanente de CIV. Gran dilatación focal del ventriculo izquierdo en su tercio basal, de pared delgada e hiperdensa, posterior a aorta ascendete y coronaria izquierda, por debajo de la arteria pulmonar, mide 4 x 4 cms Árbol tráqueo-bronquial principal permeable. Dilatación del ventrículo y la aurícula derechas, reflujo de contraste a la VCI. Áreas parcheadas de aumento de la atenuación en vidrio esmerilado bibasales. Con algunos quistes de hasta 8 mm. No se observan imágenes de condensación, derrame pleural ni neumotorax. No se observa derrame pleural. Linfonodos pretraquelaes de hasta 15 mm El mediastino superior y anterior se observa reemplazado por masa con densidad de partes blandas, que no realza tras la administración de medio de contraste, y que no desplaza estructuras adyacentes. Tiroides aumentada de tamaño. Hepatomegalia estriada.
Impresión diagnóstica: Dilatación basal anterior del ventrículo izquierdo, con aspecto de pseudoaneurima Prótesis aortica y mitral, gruesa calcificación miocardica basal del ventrículo izquierdo que contacta el anillo mitral inferior. Cardiomegalia, signos de hipertensión pulmonar. Los hallazgos descritos en mediastino superior y anterior son sugerentes de proliferación linfoide. Aspecto de hígado congestivo.